Informe de TC de tórax
Hallazgos: Estudio limitado por artefacto de movimiento respiratorio y adquisición en espiración. Tráquea y bronquios principales permeables. Atelectasia total del lóbulo superior derecho asociada a pérdida de la representación de los bronquios segmentarios. Atelectasia parcial del lóbulo inferior izquierdo con bronquios permeables. Atelectasias subsegmentarias en el lóbulo inferior derecho. No se observa nódulos sospechosos. Derrame pleural derecho laminar. Leve derrame pericárdico. Corazón de tamaño normal. Grandes vasos mediastínicos de trayecto y calibre normales. En este estudio no contrastado no se observa linfonodos mediastínicos aumentados de tamaño, ni se reconoce masas. Esqueleto torácico sin lesiones traumáticas ni destructivas. Genes de abdomen superior se observa a engrosamientos focales de la corteza de ambos riñones.
Impresión diagnóstica: Extensas atelectasias bilaterales, total del lóbulo superior derecho y parcial de ambos lóbulos inferiores mayor a izquierda Derrame pleural derecho laminar. Leve derrame pericárdico. Cicatrices corticales renales.